TC DE TÓRAX

HALLAZGOS:
Se logra adecuado contraste a nivel de arteria pulmonar y sus ramas segmentarias. No observan defectos de llene endoluminales compatibles con trombos, en el aspecto más distal de la rama derecha de la arteria pulmonar, en la rama para el segmento anterior del LSD, y basal posterior del LID. Arteria pulmonar de calibre normal, mide hasta 25 mm de diámetro máximo. La relación ventrículo derecho - ventrículo izquierdo es menor a 1 y no se observa desviación del tabique interventricular hacia la izquierda. Aorta torácica, troncos arteriales supra aorticos de calibre normales y permeables. Placas de ateroma calcificadas aorticas. Corazón de tamaño normal, sin derrame pericardico. Árbol tráqueo-bronquial principal de calibre normal y permeable. Pulmones bien insuflados, sin condensación. Bandas atelectásicas subsegmentarias bibasales. No hay derrame pleural ni neumotórax. No se observa linfonodos mediastínicos mayores a 10 mm. Sonda enteral avanzada hasta estomago. Signos de espondilosis dorsal.

IMPRESIÓN:
Tromboembolismo pulmonar derecho, sin signos de sobrecarga ventricular derecha. Bandas atelectásicas subsegmentarias bibasales. Ateromatosis aórtica.